INFORME DE TC DE TÓRAX

HALLAZGOS:
Árbol traqueo-bronquial principal permeable, sin lesiones endoluminales. Persisten innumerables opacidades pulmonares bilaterales de distribución difusa, algunas en vidrio esmerilado y otras sólidas. Con respecto al estudio previo, impresiona un leve aumento de tamaño de la mayoría de éstas. A modo de ejemplo, una de las lesiones ubicada en el segmento basal lateral del LII mide 54 mm de diámetro mayor (en estudio previo medía 51 mm), otra lesión ubicada en el segmento basal posterior del mismo lóbulo mide 72 mm de diámetro mayor (en estudio previo medía 62 mm). Superficies pleurales y pericardio sin alteraciones. Corazón de tamaño normal. Grandes vasos mediastínicos de trayecto y calibre normales. No se observan linfonodos medistínicos ni hiliares aumentados de tamaño. Esqueleto torácico sin lesiones.

IMPRESIÓN:
Control de neoplasia pulmonar avanzada, con leve aumento de tamaño de lesiones pulmonares.